Tomografía computada de tórax

Descripción de hallazgos:
Árbol traqueo-bronquial principal permeable.Traqueocele derecho. Signos de hiperinsuflación pulmonar. Toracoplastía y lobectomía superior derecha. Moderado engrosamiento pleural y gruesas calcificaciones pleurales derechas asociado a los cambios de la toracoplastía. Disminución de volumen del pulmón derecho secundario. Cambios cicatriciales parenquimatosos en el LID con calcificaciones en su espesor. Enfisema centrolobulillar bilateral con numerosas bulas bilaterales, de hasta 4cm, de predominio derecho. Engrosamiento peribronquial bilateral, asociado a nódulos mal definidos centrolobulillares, hacia aspectos bibasales anteriores y posteriores, algunos con morfología de árbol en brote. Leve dilatación bronquial y bronquiolar distal con impactación mucosa de la vía aérea en el hemitórax derecho. Nódulo sólido lobulado y con algunas espículas, en el segmento anterior del lóbulo superior izquierdo de 13 mm, con densidad en rango sólido, con una prolongación hacia la superficie pleural. No se observa derrame pleural. Corazón de tamaño normal. Pericardio sin alteraciones. Grandes vasos mediastínicos de trayecto y calibre normales. Calcificaciones parietales aórticas y de coronarias. No se observan linfonodos mediastínicos aumentados de tamaño. Esqueleto torácico sin lesiones traumáticas ni infiltrativas evidentes. Cambios degenerativos.

Impresión:
Secuelas de toracoplastía derecha. Enfisema pulmonar y bulas bilaterales. Daño pulmonar crónico de predominio derecho con algunas bronquiectasias distales e impactación mucosa de la vía aérea. Nódulo lobulado en el lóbulo superior izquierdo, que podría corresponder a una lesión neoplásica. Ateromatosis aorto-coronaria.